Tomografía computada de tórax

Hallazgos:
Pulmones parcialmente insuflados, con artefacto de movimiento respiratorio, que degrada la calidad de la imagen. Árbol traqueo-bronquial principal permeable. No se observan imágenes de condensación ni nódulos pulmonares. Pequeño quiste aéreo de pared fina del segmento anterior del lóbulo superior derecho. No se identifica derrame pleural ni neumotórax. Cardiomegalia global, sin derrame pericárdico. Grandes vasos mediastínicos de trayecto normal. Tronco de la arteria pulmonar dilatado, mide 32 mm de diámetro. No se observan linfonodos mediastínicos ni axilares mayores a 10 mm. Esqueleto torácico sin lesiones infiltrativas evidentes ni traumáticas. Aumento del tamaño tiroideo con imágenes nodulares, algunas calcificadas a izquierda.

Impresión:
Examen sin evidencias de diseminación torácica. Cardiomegalia. Dilatación del tronco de la arteria pulmonar. Bocio nodular.